Tomografía computada de tórax
Antecedentes: Observación tromboembolismo pulmonar.
Hallazgos: Adecuada opacificación de la arteria pulmonar y de sus ramas identificando numerosos defectos de llene asociados a dilatación vascular, que se originan a partir de la bifurcación de la rama pulmonar principal derecha y se extienden hacia las ramas de los lóbulos superior, medio e inferior y posteriormente hacia prácticamente todos las ramas segmentarias. Se aprecia paso de contraste en ramas segmentarias y subsegmentarias de los segmentos anterior del LSD, segmento medial del LM y segmento superior del LID. En campo pulmonar izquierdo existen defectos de llene en ramas segmentarias de la língula del segmento basal anteromedial. Corazón de tamaño conservado, con relación VD / VI que impresiona menor de 1. Calcificaciones coronarias. Tronco de la arteria pulmonar de calibre conservado, mide 22 mm. Pericardio fino, sin derrame. No se observa derrame pleural. Aorta torácica de calibre conservado. Placas ateromatosas hipodensas, con algunas polipoideas y de superficie irregular en el arco y aorta descendente distal. Troncos supraaórticos elongados, con ateromatosis mixta. Árbol traqueobronquial principal permeable. Pulmones poco insuflados, sin focos de condensación ni nódulos sospechosos. Opacidad nodular subpleural parcialmente calcificada en lóbulo superior derecho (imagen 108), posiblemente cicatricial. Bandas parenquimatosas en el aspecto posterior y periferia de ambas bases pulmonares, algunas subpleurales, que pudieran ser por hipoinsuflación. No observo linfonodos mediastínicos mayores de 10 mm. Esqueleto torácico sin lesiones agresivas evidentes. Glándula tiroides heterogénea y levemente aumentada de tamaño, con calcificaciones en lóbulo izquierdo.
Impresión diagnóstica: Extenso tromboembolismo del árbol arterial del pulmón derecho con alta carga embólica y de algunas ramas segmentarias izquierdas. No identifico signos de sobrecarga ventricular derecha por este método estudio. Ateromatosis aórtica, coronaria y supra aórtica, con algunas placas de aspecto vulnerable en aorta torácica. Bocio.